Hallazgos:
Escasas imágenes de enfisema paraseptal y centrolobulillar. Se asocia a tenues densidades centrolobulillares y algunas formaciones quísticas pequeñas no mayores de 3 a 4 mm de diámetro. Nódulo sólido periférico de 5 mm de diámetro en el lóbulo inferior izquierdo (imagen 158), con aspecto de linfonodo intrapulmonar. Nódulo sólido periférico de 3 mm de diámetro en el lóbulo inferior derecho (imagen 162). Nódulo calcificado de 4 mm en el LSD (imagen 124). Grandes vasos mediastínicos de trayecto y calibre normales. No se observa linfonodos mediastínicos aumentados de tamaño. Corazón de tamaño normal. Pericardio fino. Superficie pleural lisa.

Impresión:
Pequeños nódulos pulmonares, uno de ellos inespecífico y otro con características de linfonodo intrapulmonar. Enfisema pulmonar y densidades centrolobulillares que posiblemente representan bronquiolitis respiratoria asociada a hábito tabáquico. Las pequeñas formaciones quísticas aisladas pueden corresponder a secuelas Histiocitosis de celulas de Langerhans, también asociada a hábito tabáquico. Tráquea y bronquios principales permeables. Corazón de tamaño normal. Pericardio fino. Grandes vasos mediastínicos de trayecto y calibre normales.